HALLAZGOS:
Árbol traqueo-bronquial principal permeable. Pulmones sin imágenes de condensación. Pequeños nódulos pulmonares a izquierda, de 3 mm del segmento basal lateral (Imagen 298) y de 2 mm en el segmento apicosposterior (Imagen 133). Imágenes quísticas pulmonares bilaterales de distintos tamaños, algunas de ellas con paredes muy finas y bien definidas, otras de paredes imperceptibles o con pequeñas imágenes lineales en su espesor. Superficies pleurales y pericardio sin alteraciones. Corazón de tamaño normal. Grandes vasos mediastínicos de trayecto y calibre normales. No se observan linfonodos mediastínicos aumentados de tamaño. Tenue imagen esclerótica del cuerpo de T1 sin compromiso cortical.

IMPRESIÓN:
Pequeños nódulos pulmonares izquierdos inespecíficos Imágenes quísticas pulmonares bilaterales que plantean el diagnóstico diferencial con enfisema atípico.